Informe de TC de tórax

Hallazgos:
Adecuada opacificación de la arteria pulmonar y sus ramas principales, identificando un defecto de llene nivel de la bifurcación para el origen de las ramas segmentarias del lóbulo medio, compatibles con trombos. Tronco de la arteria pulmonar de 29 mm. Cámaras cardíacas de tamaño conservado, sin signos de sobrecarga ventricular derecha. Calcificaciones en coronarias. Pericardio fino, sin derrame. Moderado derrame pleural derecho y leve izquierdO, sin signos de loculación y con densidad líquida. Se asocian atelectasias bilaterales, siendo las más significativas la atelectasia completa del lóbulo inferior derecho y parcial del lóbulo inferior izquierdo. Aorta torácica de calibre normal, con placas ateromatosas en el arco y aorta descendente. Árbol traqueobronquial principal permeable, con algunas secreciones traqueales. Ascenso del hemidiafragma derecho. Pulmones poco insuflados, sin focos de condensación ni nódulos mayores de 6 mm. No identifico linfonodos mediastínicos mayores de 10 mm. Esqueleto torácico sin lesiones agresivas evidentes. Vía venosa yugular derecha con extremo distal en vena cava superior.

Impresión diagnóstica:
Signos de tromboembolismo pulmonar de aspecto reciente en ramas segmentarias del lóbulo medio, sin signos de sobrecarga ventricular derecha. Moderado derrame pleural derecho y leve izquierdo, con atelectasia completa del LID y parcial del LII. Ateromatosis aórtica y coronaria.